Tomografía computada de tórax

Hallazgos:
Disección aórtica aguda Standford A desde la raíz aórtica hasta aorta abdominal. Que se extiende y compromete el tronco braquiocefálico. Resto de los de grandes vasos supraaórticos con nacimiento del lumen verdadero, sin compromiso por la disección. Nacimiento de arteria vertebral izquierda de arco aórtico del lumen verdadero. Normal nacimiento de ambas arterias coronarias del lumen verdadero con ateromatosis mixta de ambas arterias coronarias. No se observa derrame pericárdico. No se observan defectos de llene en el árbol arterial pulmonar compatibles con trombos. Tronco de la arteria pulmonar de 24 mm de diámetro. Cámaras cardiacas de tamaño conservado, con relación VD/VI < 1. No se observan linfonodos mediastínicos aumentados de tamaño. No se identifica derrame pleural. Árbol traqueo-bronquial principal permeable con tubo endotraqueal a 48 mm de la carina. Pulmones adecuadamente hipoinsuflados, condensación y vidrio esmerilado en la porción declive de ambos pulmones con mayor compromiso de ambos lóbulos superiores. Fractura rasgo lineal del tercio inferior del cuerpo esternal levemente desplazada 2 mm hacia posterior. Fracturas del 4to al 6to arcos costales anteriores derechos y izquierdos.

Impresión diagnóstica:
Disección aórtica aguda Standford A características descritas, que compromete el tronco braquiocefálico. Extensa condensación y vidrio esmerilado de las porciones declives de ambos pulmones con mayor compromiso de lóbulos superiores, que podría corresponder a hemorragia pulmonar. Parece menos probable un cuadro inflamatorio-infeccioso. Fractura esternal y de arcos costales anteriores bilaterales.